Hallazgos: Árbol traqueobronquial principal permeable. Pulmones de volumen y arquitectura normal, sin áreas de consolidación ni otras alteraciones. No hay derrame pleural. Pericardio fino, sin calcificaciones ni derrame. No se observan adenopatías hiliares o mediastínicas. No se demostró lesiones óseas traumáticas ni destructiva, lesión esclerótica del tercer arco costal anterolateral izquierdo, de aspecto no agresivo.
Impresión: Sin hallazgos de significado patológico, pequeña imagen focal costal de aspecto no agresivo.